TOMOGRAFÍA COMPUTADA DE TÓRAX

HALLAZGOS:
Árbol traqueo bronquial principal permeable. No se observan focos de condensación pulmonar. Pequeñas opacidades lineales periféricas basales izquierdas, que pueden corresponder a fenómeno hipoventilatorio o fibróticos iniciales. Se observan pequeños nódulos, dos de 2 mm cada uno en el segmento anterior del lóbulo superior derecho, uno de 2 mm en el segmento lateral del lóbulo medio, uno de 3 mm en el segmento basal posterior del lóbulo inferior derecho, y uno de 2 mm en el segmento ápico posterior del lóbulo superior izquierdo. No se evidencian signos de neumotórax ni derrame pleural. Opacidad nodular paracisural menor de 6 mm. Grandes vasos mediastínicos de calibre y trayecto conservado. Se observa una placa de ateroma calcificada a nivel del arco aórtico. Cámaras cardíacas impresionan de amplitud conservada. No se observan adenopatías en este estudio sin contraste.

IMPRESIÓN:
Sin evidencias de neumonia Pequeños nódulos pulmonares de naturaleza indeterminada. Ateromatosis cálcica de la aorta.